TC de tórax

Descripción de hallazgos:
Árbol traqueobronquial principal permeable. TOT con su extremo distal a 6 cm de la carina. Focos de condensación y atelectasia de ambos lóbulos inferiores. No se observan nódulos pulmonares mayores de 4 mm. Finas bandas atelectásicas en LM y língula. Derrame pleural bilateral de moderada cuantía, sin signos de loculación. No se observa neumotórax. Grandes vasos mediastínicos de trayecto y calibre normales. Catéteres venosos centrales bilaterales con sus extremos distales en vena cava superior. Corazón de tamaño normal. No se observa derrame pericárdico. Linfonodos mediastínicos de tamaño normal. Linfonodos subcarinales calcificados sin cambios. Sonda enteral en esófago avanzada hasta abdomen. Esqueleto torácico sin lesiones.

Impresión:
Focos de condensación y atelectasia en ambos lóbulos inferiores asociado a moderado derrame pleural bilbasal. Finas bandas atelectásicas bilaterales. Resto del examen sin cambios significativos.